TC DE TÓRAX
DESCRIPCIÓN DE HALLAZGOS: Árbol tráqueo-bronquial principal permeable. Pulmones sin imágenes de condensación ni nódulos mayores de 4 mm.. Superficies pleurales y pericardio sin alteraciones. No se observa linfonodos mediastínicos aumentados de tamaño. Grandes vasos mediastínicos de trayecto y calibre normal. Corazón de tamaño normal. Reservorio con catéter venoso central izquierdo con extremo distal en vena cava superior.
IMPRESIÓN DIAGNÓSTICA: Examen sin evidencia de diseminación intratorácica de su patología de base.